Hallazgos: Árbol tráqueo-bronquial permeable. Extensos focos de vidrio esmerilado bilaterales de predominio central y distribución parcheada, asociados a relleno alveolar principalmente peribroncovascular en los lóbulos inferiores y otro foco de relleno alveolar periférico en el segmento posterior del LSD. Pequeñas imágenes cistoídeas de hasta 4 mm en segmento apical del lóbulo superior derecho en relación al vidrio esmerilado, donde previamente había un foco de relleno alveolar, asociadas a pequeñas bronquiolectasias focales. Dos nódulos de 3 mm en el segmento superior del lóbulo inferior derecho (imagen 79) y un nódulo en el segmento anterior del lóbulo superior izquierdo de 5 mm (imagen 62), sin cambios. Superficies pleurales y pericardio sin alteraciones. No se observa derrame pleural. Corazón de tamaño normal. Grandes vasos mediastínicos de trayecto y calibre normales. Tronco de arteria pulmonar mide 25 mm. No se observan linfonodos mediastínicos aumentados de tamaño. Linfonodo hiliar izquierdo de 8 mm. Esqueleto torácico sin lesiones destructivas.
Impresión: Vidrio esmerilado bilateral según lo descrito, posiblemente de naturaleza inflamatoria-infecciosa. Considerar germen oportunista (P. jiroveci). Los focos de relleno alveolar asociados sugieran sobreinfección. Pequeños nódulos pulmonares bilaterales estables en tamaño. Adenopatía hiliar izquierda.